Informe de TC de tórax
Descripción de hallazgos: Se obtiene adecuado contraste a nivel de arteria pulmonar. No se identifican defecto de llene endoluminales compatibles con trombo a nivel de arteria pulmonar ni sus ramas segmentarias. La arteria pulmonar se encuentra dilatada con un diámetro de 35 mm. La relación ventrículo derecho-ventrículo izquierdo es menor a 1. Focos de condensación en lobulo superior derecho. Traquea y árbol tráqueo bronquial principal de calibre normal. No se identifica derrame pleural ni neumotórax. Silueta cardíaca de tamaño normal, no hay derrame pericárdico. Aorta toracica y troncos arteriales supraaórticos de calibre normal. Existen algunas placas de ateromatosis cálcica parietal aórtica y en arterias coronarias.
Impresión diagnóstica: Examen negativo para tromboembolismo pulmonar. Signos de hipertensión pulmonar. Focos de condensación en lóbulo superior derecho. Ateromatosis calcica aortica y coronaria.